Tomografía computada de tórax
Descripción de hallazgos: Árbol tráqueo-bronquial principal permeable. Grandes vasos mediastínicos de trayecto y calibre normal. Pulmones bien insuflados, sin sombras de condensación. En ambos pulmones se observa aumento de densidad en vidrio esmerilado en los segmentos posteriores, que corresponden solo a fenómenos hipoventilatorios (desaparecen en prono). Nódulo de 3 mm en el segmento anterior del lóbulo superior izquierdo. Nódulo de 3mm en el segmento superior del lóbulo inferior izquierdo. Nódulo de 3mm en el segmento laterobasal del lóbulo inferior izquierdo. No se observa derrame pleural. No se observa linfonodos mediastínicos aumentados de tamaño. Corazón de tamaño normal.
Impresión diagnóstica: Examen sin evidencias de focos neumonicos. Nodulos pulmonares bilaterales de naturaleza indeterminada.